TOMOGRAFÍA COMPUTADA DE TÓRAX
HALLAZGOS: Árbol traqueo-bronquial principal permeable. Aumento del diámetro anteroposterior tráqueal. Pequeño traqueocele en el aspecto posterolateral derecho. No se identifican imágenes de condensación. Bandas atelectásicas subsegmentarias basales izquierdas. Artefacto de movimiento respiratorio que limita la evaluación, en este contexto no se identifican nódulos pulmonares sólidos de carácter sospechoso mayores de 5 mm. Nódulos calcificados bilaterales, con uno de hasta 4 mm calcificado parcialmente, en segmento basal posterior del lóbulo inferior izquierdo. Leve derrame pleural bilateral, mayor a izquierda. Pericardio sin alteraciones. Tronco arterial pulmonar mide 30 mm, con relación arteria pulmonar / aorta menor de 1. Aorta de calibre normal en sus segmentos torácicos, con placas ateromatosas parcialmente calcificadas . Troncos supraaórticos permeables, con algunas placas ateromatosas en sus orígenes. Arterias carótidas comunes elongadas. Como variante el origen de la carótida común izquierda nace del tronco arterioso braquiocefálico. Menor representación y calibre de la vena yugular izquierda, que pudiera estar en contexto de bajo flujo o por trombosis antigua. Corazón de tamaño normal. No se observan linfonodos mediastínicos, axilares ni hiliares mayores de 10 mm. Múltiples lesiones óseas escleróticas en cuerpos vertebrales multisegmentarios, escápulas, esternales y costales bilaterales de aspecto agresivo.
IMPRESIÓN DIAGNÓSTICA: Múltiples lesiones escleróticas en el esqueleto axial y periférico torácico, compatibles con implantes secundarios de neoplasia primaria conocida. Leve derrame pleural bilateral. Ateromatosis aórtica y de vasos supraaórticos.